TC de tórax
Hallazgos: El nódulo que media 2 cm en el lóbulo superior derecho actualmente mide 1.8. El nódulo que medía 11 mm en el segmento superior del lóbulo inferior no presenta cambios y el nódulo parahiliar izquierdo que medía 10 mm, actualmente mide 9 mm. El resto de los pequeños nódulos visualizados en ambos campos pulmonares no presentan significativas variaciones. No han aparecido otros nódulos. En este control no se observa derrame pleural. Grandes vasos de configuración y calibre conservado. Corazón de tamaño normal. No se observan linfonodos hiliares o mediastínicos aumentados de tamaño. Catéter de quimioterapia con extremo en vena cava superior.
Impresión: Leve disminución de tamaño de los nódulos pulmonares target al comparar con examen de octubre de 2010.